TC DE TÓRAX
HALLAZGOS: Árbol traqueo-bronquial principal permeable. Secreciones en la traquea. Pulmones adecuadamente insuflados, sin imágenes de condensación. Nódulo de 4 mm en el LSD (imagen 59). Nódulo de 3 m en el lóbulo medio (Im 92). Pequeño granuloma cálcico en el LID. Superficies pleurales y pericardio sin alteraciones. Grandes vasos mediastínicos sin alteraciones. El tronco de la arteria pulmonar mide 25 mm. Reservorio de quimioterapia en el tejido subcutáneo de la pared torácica izquierda superior, con catéter con extremo distal en vena cava superior. Linfonodos mediastínicos de tamaño normal. Corazón de tamaño normal Esqueleto torácico sin lesiones de aspecto agresivo.
IMPRESIÓN DIAGNÓSTICA: Dos pequeños nódulos derechos de naturaleza indeterminada, posiblemente un hallazgo benigno.